TOMOGRAFÍA COMPUTADA DE TÓRAX
HALLAZGOS: Árbol tráqueo-bronquial principal permeable. Pulmones adecuadamente insuflados, sin imágenes de condensación ni nódulos. Ya no se observa las opacidades seudonodulares en los lóbulos superior e inferior derechos descritas en examen previo. Tenues opacidades en vidrio esmerilado en el lóbulo superior derecho peribroncovasculares. Trazas de enfisema centrolobulillar. Superficies pleurales y pericardio sin alteraciones. Corazón de tamaño normal. Grandes vasos mediastínicos de calibre y trayecto normales. No se observa linfonodos mediastínicos de tamaño aumentado. Múltiples lesiones líticas en cuerpos vertebrales, arcos costales bilaterales, escápulas y esternón, algunas fracturadas en costillas, sin desplazamiento significativo de los segmentos óseos.
IMPRESIÓN DIAGNÓSTICA: Opacidades en vidrio esmerilado en el lóbulo superior derecho, que pudieran ser de origen inflamatorio. Lesiones óseas líticas múltiples compatibles con implantes secundarios, de mayor tamaño y número respecto de estudio previo.